Informe de TC de tórax

Hallazgos:
Se identifica numerosos nódulos pulmonares de distintos tamaños, los mayores de aproximadamente 2 cm. de diámetro, algunos con excavación central. No se identifica linfonodos mediastínicos aumentados de tamaño. Cámaras cardíacas de tamaño normal. Algunas calcificaciones en arterias coronarias y paredes aórticas.

Impresión diagnóstica:
Nódulos pulmonares compatibles con metástasis. Ateromatosis calcica aortica y coronaria